Tomografía computada de tórax

Antecedentes:
Obs tromboembolismo pulmonar.

Hallazgos:
En el territorio vascular pulmonar no se observan defectos de llene que sugieran trombos. El tronco de la arteria pulmonar de calibre conservado, mide 22 mm. Corazón de tamaño normal. Linfonodos hiliares y mediastínicos de tamaño normal. Aorta torácica trayecto y calibre conservado. Esófago de grosor conservado. Vía aérea permeable y de calibre normal. Gruesas bandas atelectásicas basales bilaterales. No se observa derrame pleural. Estructura ósea sin lesiones. Colelitiasis. Pequeños quistes renales.

Impresión:
Examen sin evidencia de tromboembolismo pulmonar. Bandas atelectásicas basales bilaterales.